Informe de TC de tórax
Antecedentes clínicos: Neumonía intrahospitalaria, Obs sobreinfectada. Se compara con tomografía de 23 de agosto de 2015.
Hallazgos: Vía aérea principal permeable. Tubo traqueal con extremo distal en el bronquio fuente derecho. Atelectasia de casi la totalidad del LII y parte del LID. Han disminuido en extensión las opacidades alveolares previamente descritas, persistiendo algunas áreas bilaterales de vidrio esmerilado de distribución en parche y algunos focos de relleno alveolar periféricos. No se observa nódulos pulmonares sospechosos. No se observa derrame pleural. Grandes vasos mediastínicos de calibre normal. Corazón de tamaño normal. Catéter central derecho con extremo distal en vena cava superior. Sonda enteral avanzada abdomen. Linfonodos mediastínicos menores de 10 mm. Alteración de la densidad ósea y secuelas de fracturas antes descritas, sin cambios.
Impresión diagnóstica: Disminución del compromiso alveolar multifocal bilateral. Atelectasia de lóbulos inferiores, mayor a izquierda. Intubación monobronquial derecha.